Informe de TC de tórax

Antecedentes clínicos:
Sospecha derrame pericárdico, leucemia linfoblástica aguda.

Descripción de hallazgos:
Vía aérea principal permeable. Engrosamiento difuso leve de las paredes bronquiales, con algunos tapones mucosos de la vía aérea distal. No se observa focos de condensación. Opacidades en vidrio esmerilado peribroncovasculares en el pulmón derecho, destacando una de morfología nodular en el segmento apical del lóbulo superior, de aproximadamente 34 mm. También se observa otras opacidades en vidrio esmerilado centrolobulillares mal definidas en el pulmón izquierdo y lóbulo inferior derecho. Derrame pleural leve bilateral. No se observa neumotórax. Grandes vasos mediastínicos permeables y de calibre conservado. Corazón de tamaño discretamente aumentado. Leve derrame pericárdico, con un espesor de 6 mm. Tejido con densidad partes blandas en el mediastino anterior, que se extiende desde el nivel del manubrio esternal hasta el tejido adiposo epipericárdico, contacta estrechamente el pericardio, sin un plano de clivaje adiposo categórico, también contacta los troncos supraaórticos, la vena braquiocefálica izquierda y el arco aórtico, así como el tronco de la arteria pulmonar, por su aspecto anterior. Linfonodos cervicales inferiores izquierdos y mediastínicos prevasculares, paratraqueales inferiores, hiliares y axilares bilaterales levemente aumentados de tamaño hasta 11 mm. Lesión insuflativa en el quinto arco costal anterior izquierdo. Secuela de fractura en el 11º arco costal posterior izquierdo. Imágenes con densidad metálica en las partes blandas de la pared torácica (perdigones). Catéter yugular derecho con extremo distal en vena cava superior.

Impresión diagnóstica:
Tejido con densidad partes blandas mediastínico anterior, posiblemente en contexto de enfermedad linfoproliferativa. Focos de vidrio esmerilado pulmonares derechos, que pueden ser de origen inflamatorio. Leve derrame pericárdico y leve derrame pleural bilateral. Pequeñas adenopatías cervicales izquierdas, axilares, hiliares y mediastínicas. Lesión infiltrativas costal izquierda.